Hallazgos:
Adecuado contraste de arteria pulmonar y ramas principales. Defecto de llene periféricos que comprometen la rama pulmonar derecha, arteria interlobar derecha, ramas lobares izquierdas con extensión a ramas segmentarias, compatibles con trombos. Tronco de la arteria pulmonar aumentada de calibre, mide aproximadamente 36 mm. Corazón aumentado de tamaño, con crecimiento de las cavidades derechas y una relación VD-VI mayor a uno. Leve derrame pericárdico. Aorta torácica de calibre normal. Linfonodos mediastínicos de tamaño normal. Vía aérea principal permeable. No se observa focos de condensación. Patrón de atenuación en mosaico pulmonar bilateral, con menor número de estructuras vasculares en las áreas hipodensas. No se observa derrame pleural ni neumotórax.

Impresión diagnóstica:
Hallazgos compatibles con TEP crónico bilateral. Signos de hipertensión pulmonar. Cardiomegalia y crecimiento de cavidades derechas. Leve derrame pericárdico.